HALLAZGOS: Derrame pleural derecho de leve a moderada cuantía. Bula de 1.8 cm de diámetro en el vértice del lóbulo superior izquierdo. Pequeños nódulos pulmonares sin variaciones, de aspecto benigno. Dilatación del esófago. No se observan linfonodos mediastínicos aumentados de tamaño. Tronco de la arteria pulmonar dilatado, de 3.5 cm de diámetro. Dilatación de cámaras derechas. Calcificaciones en el plano de la válvula mitral.